TC de tórax
ANTECEDENTES CLINICOS: Endocarditis. Obs émbolos sépticos. Se compara con examen previo del día 03/06/2014. HALLZGOS: Vía aérea principal permeable. Foco de condensación nodular periférico en el segmento anterior del LID, de mayor tamaño que en examen previo, y con aparición en su periferia de una opacidad de base pleural en forma de cuña con burbujas aéreas en su interior. Nódulos de ambos lóbulos superiores de similar tamaño, uno de ellos, el del segmento anterior del LSI se ha cavitado. Disminución de los signos de edema, persiste leve engrosamiento del intersticio axial. Derrame pleural bilateral, mayor a derecha. Atelectasias subsegmentarias en LID. Cardiomegalia. La aurícula izquierda mide 68 mm. Tronco de la arteria pulmonar dilatada, mide 32 mm. Marcapasos en región pectoral izquierda con electrodos en aurícula y ventrículo derecho. Placas calcificadas aorticas y coronarias. Cambios degenerativos de columna dorsal. Linfonodos mediastinicos e hiliares aumentados de tamaño, sin cambios.
Impresión diagnóstica: Foco de condensación en LID con aparición de una imagen sugerente de infarto pulmonar, asociado a nódulos en LS, uno de ellos cavitado, lo que hace plantear en el diagnóstico diferencial émbolos sépticos. Si bien, es probable que el infarto sea de origen infeccioso. Se sugiere Angio TC de tórax. Disminución de signos de edema intersticial asociada a aumento del derrame pleural. Resto del examen sin cambios significativos.